INFORME DE TC DE TÓRAX

HALLAZGOS:
Traquea y bronquios permeables, de calibre conservado. Leve enfisema pulmonar centrolobulillar y paraseptal. Nódulo de 4 mm en el lóbulo medio. En relación al segmento superior del lóbulo inferior derecho, en amplio contacto con la superficie mediastínica se observa una lesión nodular sólida, lobulada, de 15 mm de diámetro, con una densidad de 122 UH, luego del uso de contraste endovenoso. Hay una lesión de similar característica, ovalada, en el mediastino posterior paravertebral derecho de 2.5 cm de diámetro, de contornos bien definidos, con densidad de hasta 82 UH que demuestra captación significativa de contraste. No se observan focos de condensación ni derrame pleural. Grandes vasos del mediastino de trayecto y calibre conservado. Corazón de tamaño normal. Pericardio sin alteraciones. Linfonodos hiliares y mediastínico de tamaño dentro de límites normales. Linfonodo paraaórtico en relación a la aorta ascendente, con ávida captación del medio de contraste, de 8 mm No se observan adenopatías supraclaviculares o axilares. No se observan lesiones óseas destructivas. Lesión focal hepática en la periferia del segmento VII de 18 mm de diámetro, que capta el medio de contraste.

IMPRESIÓN:
Pequeño nódulo pulmonar derecho en el lóbulo medio, de naturaleza indeterminada. Dos formaciones nodulares en relación al mediastino posterior paravertebral que pueden corresponder a implantes secundarios. Lesión focal hepática.